Hallazgos: Se logra adecuado contraste a nivel de arteria pulmonar y ramas segmentarias. No se observan defectos de llene sugerente de trombos. Arteria pulmonar a nivel de la bifurcación de calibre normal, mide 27 mm. Cámaras cardiacas de tamaño normal, sin desviación de septo y con relación VD/VI menor a 1. Árbol tráqueo-bronquial principal permeable. Atelectasias subsegmentarias basales posteriores en forma bilateral. Leve engrosamiento septal y peribronquial, predominantemente en lóbulos inferiores. Área de engrosamiento pleural de 10 mm a nivel apical derecho. No se observa linfonodos mediastínicos mayores de 10 mm.
Impresión: Examen negativo para tromboembolismo pulmonar. Signos de edema intersticial.